Antecedentes clínicos: Status asmático y ventilación mecánica, siete días de evolución. SARS COV 2 positivo.
Hallazgos: Vía aérea central permeable. Tubo traqueal con extremo distal a 32 mm de la carina. Engrosamiento bronquial difuso, con impactaciones mucosas de la vía aérea periférica, especialmente en el lóbulo inferior derecho. Pequeños focos de condensación peribroncovasculares agrupados en el lóbulo inferior derecho, con algunas densidades nodulares centrolobulillares. Sólo un pequeño foco periférico en el segmento basal posterior del mismo lóbulo. Pequeños focos de vidrio esmerilado peribroncovasculares centrales en los lóbulos superiores y lóbulo inferior izquierdo y periférico en el segmento lateral del lóbulo medio. No se observa neumotórax ni derrame pleural. Grandes vasos mediastínicos de calibre normal. Catéteres centrales bilaterales con extremos insinuados en aurícula derecha. Corazón de tamaño normal. No se observa derrame pericárdico. Sonda enteral avanzada a estómago. Sin lesiones óseas de carácter agresivo.
Impresión: Neumonía multifocal y signos inflamatorios bronquiales bilaterales, con mayor compromiso del lóbulo inferior derecho, con patrón no sugerente de Covid 19.